Informe de TC de tórax
Descripción de hallazgos: Se logra adecuado contraste a nivel de arteria pulmonar y ramas segmentarias. No se observan defectos de llene sugerentes de trombos. Arteria pulmonar a nivel de la bifurcación de calibre normal. Cámaras cardiacas de tamaño normal, sin desviación de septo y con relación VD/VI menor a 1. Aorta de calibre conservado. Con algunas placas ateromatosas no calcificadas. Árbol tráqueo-bronquial principal permeable. Pulmones bien insuflados, sin imágenes de condensación. Escaso enfisema paraseptal. No se observa derrame pleural. No se observa linfonodos mediastínicos aumentados de tamaño. En los segmentos visibles del abdomen se observan imágenes sugerentes de quistes en ambos riñones el mayor de 4cm, asociado a aumento de la densidad del tejido adiposo adyacente.
Impresión: Examen negativo para tromboembolismo pulmonar. Ateromatosis aórtica. Escaso enfisema pulmonar Imágenes sugerentes de quistes renales, asociado a edema de aspecto inespecífico.